Tomografía computada de tórax
Hallazgos: Tráquea y vía aérea central permeables. Dilatación cilíndrica de bronquios de nivel segmentario y distales en lóbulo inferior derecho, lóbulo superior derecho y en menor medida língula-lóbulo medio. Alteración difusa de la arquitectura del parénquima pulmonar caracterizado por opacidad reticular intralobulillar de predominio periférico y en lóbulos superiores, leve aumento de la densidad en vidrio esmerilado, no homogéneo. Placas pleurales calcificadas en la superficie diafragmática a derecha, asociadas a una opacidad parenquimatosa pulmonar adyacente con confluencia de estructuras bronco vasculares concordante con atelectasia redonda, cuya morfología y tamaño no han variado significativamente respecto a estudio previo. Las estructuras vasculares del mediastino y el corazón son de calibre normal, persiste ganglios aumentados de tamaño en ambos hilios pulmonares, compartimento paratraqueal y subcarinal del mediastino, no confluentes, sin variación. En el esqueleto torácico no observo alteraciones significativas.
Impresión: Placas pleurales calcificadas asociadas a una alteración difusa del parénquima pulmonar compatibles con asbestosis, que no han variado significativamente al comparar con estudio previo. Adenopatías mediastínicas e hiliares probablemente en este mismo contexto, también estables. No observo nuevas alteraciones pulmonares.